HALLAZGOS:
Tráquea y bronquios permeables, de calibre conservado. Enfisema centro lobulillar y paraseptal bilateral con bulas confluentes en los segmentos posteriores de los lóbulos inferiores. Nódulo de 7 mm. en el lóbulo superior derecho que no presentaría cambios según informe de tomografía previa. No se observan focos de condensación. No se observa derrame pleural. Grandes vasos de trayecto y calibre conservado. Arteriosclerosis aórtica y de arterias coronarias. Corazón de tamaño normal. Pericardio sin alteraciones. Linfonodos hiliares y mediastínicos en rangos normales.

IMPRESIÓN:
Enfisema pulmonar. Nódulo pulmonar en el lóbulo superior derecho que no presentaría cambios según informe de tomografía previa. Arteriosclerosis aórtica y de arterias coronarias.